Descripción de hallazgos: Tráquea y bronquios principales permeables. En tráquea superior se ve una saliente de perfil anterior, compatible con el antecedente de traqueostomía reciente. En el parénquima pulmonar se advierte una opacidad tenue en vidrio esmerilado que predomina en los lóbulos superiores y múltiples nódulos en ambos campos pulmonares inferiores de 5 mm, hay dos nódulos de mayor tamaño, uno en el segmento anterior del lóbulo superior derecho de 7 mm y otro de base pleural en el segmento medial del lóbulo medio, de 1 cm, con halo periférico. Múltiples atelectasias y bandas parenquimatosas en ambos lóbulos inferiores. No observo derrame pleural. En el mediastino no se observa adenopatías. La aorta y la arteria pulmonar son de calibre normal, está última mide 2,4 cm a nivel del tronco. Corazón de tamaño normal. No hay derrame pericárdico.
Impresión diagnóstica: Múltiples nódulos pulmonares, uno de ellos a nivel del lóbulo medio, presenta halo periférico. No se puede descartar infección por hongos. Tenue aumento de la densidad en vidrio esmerilado, más probablemente manifestación residual de infección por neumocystis reciente.